TC de tórax
Hallazgos: Árbol traqueo-bronquial principal permeable. No se observa focos de condensación. Imagen nodular en el segmento basal lateral del lóbulo inferior derecho (imagen 189), similar a examen previo. No se observa otros nódulos. No se observa derrame pleural. Superficies pleurales y pericárdica sin alteraciones. Corazón de tamaño normal. Ateromatosis calcificada en arterias coronarias. Grandes vasos mediastínicos de calibre conservado. Ateromatosis aórtica calcificada. No se observa adenopatías mediastínicas. No se observan lesiones óseas destructivas. Puente óseo entre el tercer y cuarto arcos costales posteriores izquierdos.
Impresión diagnóstica: Examen sin evidencia de diseminación torácica. Ateromatosis cálcica aórtica y coronaria.